Descripción de hallazgos: Vía area permeable. Persiste sin cambios, atelectasia cicatricial parcial del lóbulo superior derecho con dilatación bronquial y opacidades lineales cicatriciales. Moderado-severo enfisema pulmonar centrolobulillar y paraseptal mayor en la mitad superior de ambos pulmones. Áreas de mayor transparencia a derecha, con pérdida de visualización de estructuras vasculares, sugerente de bronquiolitis constrictiva. Múltiples nódulos calcificados, sugerentes de granulomas, en ambos lóbulos superiores. El nódulo del lóbulo medio, no presenta mayores variaciones en forma ni tamaño, actualemtne mide hasta 5 mm de diámetro mayor. No se observan focos de condensación. Calcificaciones parietales a nivel de aorta ascendente, cayado y carótida izquierda. Corazón de tamaño normal. Linfonodos mediastínicos normales.
Impresión: Pequeño nódulo pulmonar no calcificado en el lóbulo medio de naturaleza indeterminada, sin cambios respecto a examen previo. Moderado a severo enfisema pulmonar. Fenómenos de bronquiolitis constrictiva, según descripción. Atelectasia cicatricial y bronquiectasias en el lóbulo superior derecho como secuelas de tuberculosis, sin cambios respecto a examen previo. Ateromatosis aórticas y de vasos supraaórticos.